TOMOGRAFÍA COMPUTADA DE TÓRAX

HALLAZGOS:
Vía aérea principal permeable. No se observa focos de condensación ni nódulos pulmonares sospechosos. Bandas parenquimatosas en el lóbulo superior derecho, asociadas a leve retracción de estructura bronquiales, de aspecto cicatricial. No se observa derrame pleural. Grandes vasos mediastínicos de calibre normal. Calcificaciones parietales aórticas, principalmente en el arco. No se observa placas calcificadas en la aorta ascendente tubular. Pequeñas calcificaciones parietales en los senos de Valsalva. Corazón de tamaño normal. Extensas calcificaciones en arterias coronarias. No se observa derrame pericárdico. Linfonodos mediastínicos menores de 10 mm. Esqueleto torácico sin lesiones destructivas.

IMPRESIÓN:
Ateromatosis aortocoronaria.